Hallazgos: Árbol tráqueo-bronquial principal permeable. Secreciones en la traquea. Grandes vasos mediastínicos de trayecto y calibre normal. Pulmones bien insuflados, sin imágenes de condensación ni derrame pleural. No se observan nódulos mayores de 3 mm. Enfisema paraseptal y centrolobulillar mayor en los lóbulo superiores. Opacidades reticulares bibasales subpleural que corresponden a fenómenos hipoventilatorios. No se observa linfonodos mediastínicos aumentados de tamaño. Corazón de tamaño normal. Ateromatosis en aorta ascendente, cayado y en arterias coronarias
Impresión: Enfisema paraseptal y centrolobulillar de predominio en lóbulos superiores. Ateromatosis aórtica y en arterias coronarias